TC de tórax

Descripción de hallazgos:
Tráquea y bronquios principales permeables, de calibre normal. Banda atelectásica en el segmento lingular. No se observa condensación ni nódulos pulmonares mayores de 3 mm. No se observa derrame pleural. Grandes vasos de trayecto y calibre normal. La aorta ascendente mide 28 mm. y la descendente 23 mm. El tronco de la arteria pulmonar mide 27 mm. El corazón es de tamaño normal. Pericardio sin alteraciones. Linfonodo de 15 mm. de diámetro paratraqueal, pero con hilio adiposo conservado. Nódulo tiroídeo intratorácico de 30 mm. de diámetro.

Impresión:
Linfonodo aumentado de tamaño paratraqueal. Banda atelectásica del segmento lingular. Nódulo tiroídeo parcialmente intratorácico.